Informe de TC de tórax

Hallazgos:
Al comparar con estudio previo del 01 de Febrero han disminuido las opacidades de relleno alveolar y en vidrio esmerilado en los lóbulos superiores, persistiendo sólo algunas zonas de condensación de menor tamaño y leve engrosamiento septal. No se observa engrosamiento del intersticio peribroncovascular. Persiste moderado derrame pleural bilateral con leve disminución especialmente en el lado izquierdo, asociado a condensación atelectásica a derecha. En el mediastino los grandes vasos presentan configuración y calibre conservado. No se observa linfonodos hiliares o mediastínicos aumentados de tamaño. Han disminuido de tamaño las adenopatías axilares, de las regiones claviculares y cervicales bajas, visibles en estudio previo. No se han agregado otras adenopatías.

Impresión:
Disminución del compromiso pulmonar visible en estudio previo y disminución de tamaño de las adenopatías descritas. Derrame pleural bilateral sin cambios significativos.